TC DE TÓRAX

HALLAZGOS:
Árbol traqueo-bronquial principal permeable. En el segmento apical del lóbulo superior derecho, en situación subpleural, se observan pequeñas dilataciones bronquiales con impactación mucosa densa. Adyacente a esta se visualiza un pequeño nódulo calcificado menor de 3 mm. Dos nódulos de 3 mm en segmentos apicoposterior del lóbulo superior y basal lateral del lóbulo inferior a izquierda. No se observan condensaciones. Banda atelectásica basal derecha. Imagen quística de 7 mm en segmento anterior del lóbulo superior derecho, inespecífica. Superficies pleurales y pericardio sin alteraciones. Corazón de tamaño normal. Grandes vasos mediastínicos de calibre normal. Linfonodos hiliares bilaterales de 6 mm a derecha y 8 mm a izquierda. Esqueleto torácico sin lesiones.

IMPRESIÓN DIAGNÓSTICA:
Nódulos pulmonares derechos compatibles con impactación mucosa. Pequeños nódulos pulmonares izquierdos de naturaleza indeterminada. Linfonodos hiliares bilaterales levemente aumentados de tamaño.